Hallazgos:
Árbol traqueo-bronquial principal permeable, con escasas secreciones traqueales. Enfermedad pulmonar caracterizada por areas de retículo con bronquiolectasias por tracción y extensa panalización en las bases, particularmente a derecha. Enfisema paraseptal en los lobulos superiores. Area de condensación y vidrio esmerilado en el segmento superior del lóbulo inferior derecho, extendiéndose parcialmente hacia segmentos basales. Adenopatía de hasta 15 mm paratraqueal inferior derecha, subcarinales e hiliares derechas parcialmente calcificadas. Aumento de calibre de las ramas principales de la arteria pulmonar. Leve ateromatosis aórtica. Aparente crecimiento de cámaras cardiacas derechas. Fracturas costales antiguas a derecha. Lesión de estirpe lipomatosa en la cabeza humeral derecha de 10 mm. Quiste renal izquierdo de 8 cm

Impresión:
Enfermedad pulmonar difusa fibrosante, de patrón compatible con UIP, asociada a enfisema. Area de condensación y vidrio esmerilado en LID. El diagnóstico diferencial incluye neumonia vs neoplasia. Aumento de calibre de las ramas de la arteria pulmonar principal, que puede estar en el contexto de hipertensión pulmonar.